Tomografía computada de tórax
Hallazgos: Examen con buena opacificación de la arteria pulmonar y sus ramas. Artefactos de movimiento. Se observan defectos de llene central compatibles con trombos agudos en ramas segmentarias para los segmentos apical, anterior y posterior del LSD, lóbulo medio, segmentos basales LID, lingular, anterior del LSI y ramas segmentarias del LII. Tronco de la arteria pulmonar de 29 mm de diámetro. Cámaras cardiacas de tamaño conservado, con relación VD/VI < 1. Grandes vasos mediastínicos sin alteraciones. Ateromatosis aortica y coronaria. No se observan linfonodos mediastínicos aumentados de tamaño. Superficies pleurales y pericardio sin alteraciones. Árbol traqueo-bronquial principal permeable. Nodulo en vidrio esmerilado de 6 mm en el segmento apicoposterior del LSI. Nodulo solido de 9 mm en el segmento apicoposterior del LSI. Nodulos calcificados de 4 mm en segmento posterior del LSD y lóbulo medio. Imagen quística de 8 mm en lóbulo medio. Atelectasias basales subsegmentarias. Esqueleto torácico sin lesiones traumáticas ni infiltrativas evidentes.
Impresión: Signos de tromboembolismo pulmonar agudo, sin signos de sobrecarga ventricular . Nodulos pulmonares solido y en vidrio esmerilado de naturaleza indeterminada. Controlar. Ateromatosis aórtica y coronaria.